TOMOGRAFÍA COMPUTADA DE TÓRAX
HALLAZGOS: Arbol tráqueo bronquial permeable. Pulmones adecuadamente insuflados, sin imágenes de condensación, múltiples nódulos de menos de 4 mm bilaterales. Superficies pleurales y pericardio sin alteraciones. Corazón de tamaño normal. Grandes vasos mediastínicos de trayecto y calibre normal. El tronco de la arteria pulmonar mide 28 mm. No se observan linfonodos mediastínicos aumentados de tamaño. A nivel de la pared torácica anterior se observa concavidad de la pared, con disminución de diámetro anteroposterior respecto del transverso, que resulta en índice de Haller de aprox. 2,5. Adicionalmente hay una inclinación del esternón de 15 grados con el lado izquierdo más alto.
IMPRESIÓN DIAGNÓSTICA: Pectus excavatum, tilt esternal. Nódulos pulmonares de aspecto indeterminado.